TOMOGRAFÍA COMPUTADA DE TÓRAX

DESCRIPCIÓN DE HALLAZGOS:
Árbol tráqueo-bronquial principal permeable. Grandes vasos mediastínicos de trayecto y calibre normal. Nódulo de 3 mm en el segmento apical de LSD. Nódulo de 4mm en segmento anterior del LSD. Nódulo de 4.8 mm en el segmento basal medial del LID. Nódulo de 5 mm en el segmento basal lateral del LID. Nódulo de 5 mm en el segmento lingular inferior. Nódulo periférico de 3 mm en el segmento superior del LII. Nodulo de 4 mm en el segmento superior del LII. No se observa derrame pleural. No se observa linfonodos mediastínicos aumentados de tamaño. Corazón de tamaño normal. Cateter de quimioterapia con su extremo distal en vena cava superior.

IMPRESIÓN DIAGNÓSTICA:
Pequeños nódulos pulmonares de naturaleza indeterminada.